INFORME DE TC DE TÓRAX

DESCRIPCIÓN DE HALLAZGOS:
Examen con adecuada opacificación del tronco de la arteria pulmonar y sus ramas, sin identificarse defectos de llene compatibles con trombos. El tronco de la arteria pulmonar mide 26 mm. Corazón de tamaño normal, sin signos de sobrecarga del ventrículo derecho. Ateromatosis coronaria. Aorta y vasos arteriales supraaórticos permeables y de calibre normal, con ateromatosis. Menor calibre del aspecto distal de la vena yugular interna izquierda. Adenopatías subaórtica e hiliar derecha de hasta 12 mm. No se identifica derrame pleural ni pericárdico. Vía aérea principal permeable. Leve enfisema paraseptal y centroacinar. Focos de vidrio esmerilado y de condensación bilaterales, algunos de morfología redondeada, de distribución predominantemente periférica y que comprometen todos los lóbulos pulmonares, con mayor compromiso de las regiones basales. No se aprecian lesiones óseas de carácter agresivo. Disminución de altura del cuerpo vertebral C6. Divertículos colónicos sin signos de complicación.

IMPRESIÓN DIAGNÓSTICA:
Examen sin evidencia de tromboembolismo pulmonar. Neumonía multifocal, con patrón altamente sugerente de COVID-19. Leve enfisema pulmonar. Adenopatías mediastínicas. Signos sugerentes de oclusión antigua de vena yugular interna izquierda. Ateromatosis aortocoronaria y de vasos supraaórticos. Divertículos colónicos no complicados.